INFORME DE TC DE TÓRAX
DESCRIPCIÓN DE HALLAZGOS: Arbol tráqueo bronquial principal permeable. No se observa focos de condensación ni nódulo sólidos mayores de 3 mm. Se observa escaso enfisema paraseptal. Superficie pleural y pericárdica sin alteraciones. Grandes vasos mediastínicos de trayecto y calibre conservado. Corazón de tamaño normal. Linfonodos mediastínico de tamaño conservado. Linfonodos calcificado axilar izquierdo. Pequeños nódulos tiroideos bilaterales. Esqueleto óseo sin lesiones. Se observan dos lesiones focales hepáticas, la mayor mide 26 mm, hipodensa, con realce nodular periféricoubicada en segmento VIII.
IMPRESIÓN: No se identifica nódulo pulmonar. Enfisema paraseptal. Lesiones focales hipodensas hepáticas, posiblemente hemangiomas. Nódulos tiroideos.